TC DE TÓRAX
DESCRIPCIÓN DE HALLAZGOS: Tráquea y bronquios de calibre normal. No se identifica lesiones nodulares pulmonares sospechosas ni áreas de condensación. Calcificaciones micronodulares, la mayoría ramificadas periféricas en língula y lóbulos inferiores. Mínimo enfisema pulmonar paraseptal. Superficies pleurales lisos. Corazón de tamaño normal. Arteria pulmonar de calibre conservado. Aorta de calibre normal. Leve dilatación de arteria bronquial hasta 3 mm, nace del arco aórtico. No se identifica adenopatías mediastínicas ni axilares. No se identifica lesiones óseas destructivas. Cambios degenerativos de la columna dorsal. Aumento difuso de tamaño de la glándula tiroides.
IMPRESIÓN: Examen sin evidencias de compromiso metastásico. Osificaciones dendritiformes bilaterales, inespecíficas, pudieran traducir áreas de fibrosis pulmonar. Bocio difuso. Mínimo enfisema pulmonar.